HALLAZGOS: Vía aérea principal permeable. Pulmones con múltiples focos de vidrio esmerilado en todos los lóbulos, de predominio periférico, asociado a áreas de condensación de similar distribución en los lóbulos inferiores y en el segmento posterior del lóbulo superior derecho. Engrosamiento septal bilateral, mayor en los lóbulos superiores. Nódulo sólido intracisural izquierdo de 10 mm (imagen 186), compatible con linfonodo intrapulmonar. No se identifica derrame pleural ni pericárdico. Corazón de tamaño normal. Grandes vasos mediastínicos de calibre conservado. Adenopatías paratraqueal inferior derecha de 11 mm e hiliar izquierda de 10 mm. Esqueleto torácico sin lesiones traumáticas ni destructivas.
IMPRESIÓN: Neumonía multifocal con patrón altamente sugerente de COVID-19. Adenopatías mediastínica e hiliar izquierda, posiblemente reactivas.